TOMOGRAFÍA COMPUTADA DE TÓRAX
HALLAZGOS: Árbol tráqueo bronquial principal permeable. Distorsión del bronquio segmentario anterior del lóbulo superior derecho con atelectasia cicatricial de este segmento. En el segmento basal lateral del lóbulo inferior izquierdo se observa también una banda parenquimatosa de aspecto cicatricial. No se observa focos de condensación. Fino tracto lineal de aspecto residual en segmento basal antero medial del lóbulo inferior izquierdo. No se observa derrame pleural. Ganglios calcificados subcarinales. Cámaras cardiacas de tamaño normal. Calcificaciones de arterias coronarias.